TC DE TÓRAX
HALLAZGOS: Árbol traqueo-bronquial principal permeable. No se observan focos de condensación. Persisten sin variaciones significativas los nódulos de 3 mm en el segmento basal lateral del lóbulo inferior izquierdo (imagen 196 y 211). No han aparecido otros nódulos pulmonares mayores de 4 mm. Superficies pleurales y pericardio sin alteraciones. Corazón de tamaño normal. Grandes vasos mediastínicos de calibre conservado. Examen sin adecuada opacificación de la arteria pulmonar, identificándose una dudosa opacidad endoluminal en la rama para el segmento basal posterior izquierdo, que impresiona corresponder a un artefacto de flujo. No se identifican linfonodos mediastínicos mayores de 10 mm. Esqueleto torácico sin lesiones de aspecto agresivo.
IMPRESIÓN: Nódulos pulmonares de naturaleza indeterminada, estables.